Tomografía computada de tórax

Descripción de hallazgos:
Árbol tráqueo bronquial principal permeable. Opacidad en vidrio esmerilado bilateral con patrón en mosaico y septos interlobulillares engrosados en las bases. Ha disminuido discretamente con respecto a tomografia computada previa . Pequeños nodulos pulmonares bilaterales sin cambios. Linfonodo mediastínico aortopulmonar aumentado de tamaño (16 mm en el eje menor). Discreto enfisema centro-lobulillar. Corazón de tamaño normal. Catéter de quimioterapia con su extremo distal en aurícula derecha. No se observa derrame pleural ni pericárdico.

Impresión:
Enfermedad pulmonar difusa con patron en vidrio esmerilado. En el diagnóstico diferencial considerar enfermedad pulmonar infecciosa por germen oportunista vs toxicidad a drogas.